Informe de TC de tórax

Hallazgos:
Examen técnicamente adecuado, con buena opacificación de la arteria pulmonar y sus ramas. Defectos de llene hipodensos y centrales asociados a dilatación de las arterias, para ambos lóbulos inferiores y arterias segmentarias basal anterior derecha y basal lateral y posterior izquierdas, compatibles con trombos de aspecto reciente. Tronco de la arteria pulmonar de 30 mm de diámetro. Cardiomegalia con cámaras cardiacas de tamaño conservado y relación VD/VI < 1. Resto de grandes vasos mediastínicos sin alteraciones. No se observan adenopatías mediastínicas. No se observa derrame pleural ni pericárdico. Árbol traqueo-bronquial principal permeable. Focos de condensación en los segmentos apical derecho, apicoposterior y anterior del LSI y lingulares. En los segmentos basal posterior y lateral izquierdos,. Ateromatosis calcificada aórtica Esqueleto torácico sin lesiones óseas traumáticas ni destructivas

Impresión diagnóstica:
Hallazgos compatibles con tromboembolismo pulmonar bilateral, de aspecto reciente, sin signo de sobrecarga ventricular. Cardiomegalia. Focos de condensación en ambos lóbulos superiores y Língula. Opacidades en el lóbulo inferior izquierdo, que podrían corresponder a focos de infarto Ateromatosis aórtica calcificada